Informe de TC de tórax
Descripción de hallazgos: Árbol tráqueo-bronquial principal permeable. Significativo engrosamiento de paredes bronquiales en lóbulos inferiores. Grandes vasos mediastínicos de trayecto y calibre normal. El tronco de la arteria pulmonar mide 26 mm. Aorta ascendente mide 32 mm y aorta descendente mide 22 mm, con calcificaciones parietales a nivel del arco aortico. Enfisema centrolobulillar y paraseptal moderado que predomina en ambos lóbulos superiores, asociado a bulas apicales derechas. Nódulo en el segmento basal posterior derecho de 6 mm. Bandas atelectasicas basales bilaterales. No se observa derrame pleural. No se observa linfonodos mediastínicos aumentados de tamaño. Corazón de tamaño normal. Nódulo de 16 mm. suprarenal derecho y 17 mm a izquierda.
Impresión: Enfisema centrolobulillar y paraseptal moderado, asociado a alteración difusa de la vía aérea y atelectasias basales. Nódulo pulmonar basal derecho, de naturaleza indeterminada. Nódulo suprarenal bilateral.